Tomografía computada de tórax

Descripción de hallazgos:
Enfisema paraseptal y centrolobulillar predominantemente en lóbulos superiores. Nódulo espiculado de 10 mm., con broncograma aéreo, en el segmento lateral del lóbulo medio. Aorta descendente dilatada, mide 40 mm. Arteria pulmonar y aorta ascendente de calibre conservado. Ateromatosis aortica del arco y segmento descendente. Linfonodo de 10 mm prevascular. Dos linfonodos de 8 mm en hilio derecho. Linfonodos retroaorticos de 8 mm (2) a nivel de la aurícula izquierda y caudal al seno coronario. Pleura y pericardio sin alteraciones. Corazón de tamaño normal. Estructura ósea sin hallazgos significativos.

Impresión diagnóstica:
Nodulo pulmonar sospechoso del LM. Se sugiere control en seis u ocho semanas con TC no contrastada para descartar origen inflamatorio. Adenopatias mediastinicas e hiliar derecha. Enfisema pulmonar. Dilatacion de aorta descendente.